DESCRIPCIÓN DE HALLAZGOS: Se logra adecuado contraste a nivel de arteria pulmonar y ramas segmentarias. Se observa un defecto de llene de la arteria para el segmento basal antero medial izquierdo. No se observan otros defecto de llene. Cámaras cardiacas de tamaño normal, sin desviación de septo y con relación VD/VI menor a 1. Grandes vasos de trayecto normal. La aorta ascendente mide 32 mm y la aorta descendente 21 mm. Catéter subclavio derecho y yugular ipsilateral, este último pasa a vena cava inferior. El tronco de la arteria pulmonar mide 29 mm. Placas de ateroma calcificadas en aorta y arterias coronarias. Tráquea y bronquios principales permeables. Dilatación bronquial cilíndrica y varicosa en todos los lóbulos, más destacado en los lóbulos inferiores de similar aspecto a examen previo. Aumento de los opacidades pulmonares, en vidrio esmerilado y condensaciones, en ambas bases pulmonares, en segmento superior del LID, lóbulo medio y língula de predominio subpleural y peroibroncovasculares. Los focos de vidrio esmerilado focal de distribución centrolobulillar en lóbulo superior derecho han desaparecido.Imag´nes reticulares y bronquiectasias por tracción en ambas bases pulmonares. Enfisema paraseptal No se observan nódulos pulmonares mayores de 3 mm. No se observa derrame pleural. Corazón de tamaño normal. Pericardio sin alteraciones. Aumento de tamaño de linfonodos mediastínicos, paratraqueales, subcarinales e hiliares y parietales normales. Dilatación esofágica de similar cuantía que en examen previo..
IMPRESIÓN: Tromboemblismo pulmonar del segmento basal antero medial izquierdo. Enfermedad pulmonar difusa caracterizada por opacidades en vidrio esmerilado y condensaciones peribroncovasculares, tambien con bronquiectasias bilaterales, difusas bilaterales. Considerar en diagnóstico diferencial NSIP y neumonia organizada.